TC de tórax
Descripción de hallazgos: Se logra una adecuada opacificación de grandes vasos. Tronco de la arteria pulmonar de calibre normal (2.5 cm.). En aorta descendente proximal se observa saliente de perfil anterior, sacular de 4,6 cm de diámetro, con cuello de 1,6 cm. El lumen de esta formación sacular presenta un trombo mural de aproximadamente 1 cm. Aorta ascendente y descendente distal a la lesión de calibre normal, sin evidencias de disección, ni trombosis. Corazón de tamaño normal, sin derrame pericárdico. Como variante anatómica se observa arteria vertebral a izquierda que nace del cayado aórtico. Arbol tráqueo bronquial principal permeable. No se observan imágenes de condensación ni derrame pleural. Linfonodo de ventana aorto pulmonar aumentado de tamaño y mide hasta 16 mm. de longitud.
Impresión: Control de tratamiento, la morfología actual corresponde a un pseudoaneurisma sacular del itsmo, parcialmente trombosado.